Descripción de hallazgos: Examen limitado por artefactos de movimiento respiratorio e hipoinsuflación, en este contexto se logra adecuada opacificación para la evaluación del tronco de la arteria pulmonar y de sus ramas principales hasta bronquios segmentarios, no identificando defectos de llene sugerentes de tromboembolismo pulmonar. Hacia las ramas arteriales subsegmentarias se observa disminución progresiva del medio contraste, posiblemente por artefacto de flujo. Corazón aumentado de tamaño, con dilatación auricular derecha. Adecuada relación de las cámaras ventriculares (VD / VI menor de 1). Tronco de la arteria pulmonar de calibre normal, mide 29mm. Vía aérea principal permeable, con aumento del diámetro anteroposterior de la tráquea. Enfisema centroacinar sustancial y paraseptal leve. Retículo subpleural, bronquiectasias y bronquiolectasias por tracción en bases pulmonares, mayor a derecha que no han variado significativamente. También se aprecian similares cambios, aunque en menor cuantía en língula inferior y lóbulo medio. No identifico imágenes categóricas de panalización en este estudio. Engrosamiento septal bilateral y del plano cisural. Opacidades pleuroparenquimatosas apicales bilaterales. Quiste aéreo de 14 mm en segmento basal posterior del LID, sin cambios. Opacidad nodular en segmento superior del LID (imagen 115), que no ha variado y pudiera corresponder a imagen de impactación mucosa bronquial. Aumento del derrame pleural , siendo actualmente moderado bilateral, con lóculos intracisurales bilaterales de mayor tamaño. En cavidad pleural izquierda los lóculos paravertebral y posterolateral basal también han aumentado de tamaño. Calcificaciones en vasos coronarios. Moderado derrame pericárdico que no ha aumentado significativamente. Dilatación de aorta torácica ascendente y del arco, con calibre máximo de 43 mm. Placas ateromatosas aórticas mixtas y algunas en vasos supraaórticos. Calcificaciones en el plano valvular aórtico. Linfonodos mediastínicos sin cambios. No se observa lesiones óseas destructivas. Resto sin cambios.
Impresión: No se identifican imágenes de categóricas de tromboembolismo pulmonar central ni en ramas arteriales evaluables. Enfisema pulmonar moderado. Signos de enfermedad pulmonar intersticial difusa con elementos de fibrosis, sin cambios. Aumento significativo del derrame pleural bilateral, siendo actualmente moderado y con signos de loculación. Cardiomegalia y moderado derrame pericárdico. Leve dilatación de la aorta ascendente, ateromatosis aortocoronaria y de vasos supraaórticos.